Tomografía computada de tórax

Hallazgos:
Árbol traqueo-bronquial principal permeable. Leve engrosamiento de las paredes bronquiales. Pulmones adecuadamente insuflados, con opacidades nodulares centrolobulillares en vidrio esmerilado bilaterales, de predominio central peribroncovascular. Nódulo pulmonar de 4 mm en el segmento lateral del lóbulo medio, de 3 mm en el segmento anterior del LSI y de 10 y 6 mm en el LID. Superficies pleurales y pericardio sin alteraciones. Corazón de tamaño normal. Dilatación del tronco de la arteria pulmonar, mide 32 mm. Arteria subclavia derecha aberrante como variante. Resto grandes vasos mediastínicos de trayecto y calibre normales. No se observan linfonodos mediastínicos aumentados de tamaño. Hemangioma en el cuerpo vertebral de T12. Catéter venoso yugular derecho con extremo en vena cava superior.

Impresión diagnóstica:
Opacidades nodulares bilaterales en vidrio esmerilado que sugieren una hemorragia alveolar según antecedente clínico. Dilatación del tronco de la arteria pulmonar . Nódulos pulmonares pequeños de naturaleza indeterminada.